TC de tórax
Descripción de hallazgos: Tráquea y bronquios fuentes permeables. Atelectasia casi completa del lóbulo medio asociada a amputación del bronquio lobar, sin identificarse ocupación endoluminal. Las estructuras vasculares para este lóbulo son pequeñas. Nódulos sólidos de 3 mm en el segmento anterior del LSI (imagen 38) y de 4 mm en la língula (imagen 56), este último parcialmente calcificado. Pequeño focos de atenuación en vidrio esmerilado en segmento superior del LII y segmentos basales de LID. Opacidades lineales asociadas a vidrio esmerilado en el segmento basal medial del LID, de aspecto residual. Atelectasia parcial lingular. Superficies pleurales y pericardio sin alteraciones. Linfonodo subcarinal de 11 mm. Linfonodos hiliares derechos de hasta 10 mm. Grandes vasos mediastínicos de calibre y trayecto normales. Corazón de tamaño normal. Dilatación de arterias bronquiales hasta 3 mm, la que se dirigen hacia el hilio pulmonar derecho. Nódulos tiroideos bilaterales hipodensos de hasta 4 mm. Incurvación escoliótica en decúbito de convexidad derecha. No se observan lesiones óseas traumáticas ni destructivas en el esqueleto torácico.
Impresión: Atelectasia del lóbulo medio asociada a amputación del bronquio lobar, asociada a adenopatías subcarinales e hiliares derechas. Considerar etiología neoplásica dentro del diagnóstico diferencial. Escaso vidrio esmerilado en lóbulos inferiores, podría estar en el contexto de un proceso inflamatorio o corresponder a focos de hemorragia alveolar.. Pequeños nódulos pulmonares derechos de naturaleza indeterminada.